Informe de TC de tórax
Descripción de hallazgos: Examen técnicamente limitado por artefacto de movimiento, alcanzando adecuada opacificación de la arteria pulmonar y sus ramas. En estas condiciones no se observan defectos de llene en el árbol arterial pulmonar evaluable compatibles con trombos. Tráquea con secreciones. El bronquio fuente derecho se amputa en su tercio proximal. El árbol bronquial izquierdo se encuentra permeable. Existen áreas de destrucción del parénquima pulmonar derecho, con colecciones hidroaéreas, que podrían tener localización intrapulmonar, las que podrían tener conexión con la cavidad pleural, la cual también impresiona tener derrame, neumotótax e imágenes que sugerentes de adherencias. Estos cambios determinan el desplazamiento de las estructuras mediastínicas hacia la izquierda, con compresión parcial de las cámaras cardiacas derechas. Derrame loculado en relación al aspecto anterior del tórax, de 5 cm de longitud. Áreas de condensación-atelectasicas en parénquima pulmonar derecho remanente. El parénquima pulmonar izquierdo, no muestra condensaciones. Banda atelectásica lingular. El tronco de la arteria pulmonar de 17 mm de diámetro, y su rama izquierda 21 mm. Vena pulmonar inferior derecha, no visualizada, posiblemente comprimida. Las otras venas pulmonares muestran calibre disminuido. El resto de los grandes vasos mediastínicos no muestra alteraciones significativas. No se logra identificar el conglomerado de adenopatías mediastínicas visible en examen previo, debido a las extensas alteraciones previamente descritas. No se observa derrame pericárdico. Neumoperitoneo y enfisema de la pared abdominal. Moderada ascitis. Realce heterogéneo de ambos riñones, con focos de hipoperfusión en cuña, ue podrían corresponder a isquemia en este estudio no dirigido. . Resto sin cambios significativos.
Impresión: Examen sin evidencia de tromboembolismo en los segmentos evaluables de la arteria pulmonar. Destrucción del parénquima pulmonar derecho, con colecciones hidroaéreas posiblemente intrapulmonares, que impresionan asociarse a hidroneumotórax con imágenes sugerentes de adherencias pleurales. Estos cambios desplazan las estructuras mediastínicas hacia contralateral, con las características previamente descritas. Neumoperitoneo y enfisema de la pared abdominal, posiblemente por contigüidad, sin poder descartar una causa intraabdominal. Signos de ascitis. Posibles focos de hipoperfusión en ambos riñones en este estudio no dirigido.